TC de tórax
Descripción de hallazgos: Aorta torácica de calibre normal y permeable, sin imágenes parietales espontáneamente densas ni flap de disección. Origen de troncos supraaórticos, tronco celíaco, arterias mesentérica superior e inferior y arterias renales permeables. Tronco de la arteria pulmonar de calibre normal. Corazón de tamaño normal. En el septo, a nivel de su tercio medio, se observa una imagen alargada comunicada con la cavidad ventricular izquierda, que retiene el medio de contraste. No se observa derrame pericárdico. Linfonodos mediastínicos de tamaño normal. Tráquea y bronquios principales permeables. No se observa focos de condensación. No se observa derrame pleural ni neumotórax.
Impresión: Imagen sugerente de divertículo ventricular izquierdo.